TOMOGRAFÍA COMPUTADA DE TÓRAX

DESCRIPCIÓN DE HALLAZGOS:
Tráquea y bronquios centrales permeables. Parénquima pulmonar de transparencia y arquitectura conservadas, sin imágenes de condensación ni nódulos. Quiste aéreo en la língula, sin cambios. No se demuestra nódulos sospechosos. En el mediastino no se demuestra adenopatías, cisura accesoria de la vena ácigos. Corazón y vasos mediastínicos de calibre y trayecto normal.

IMPRESIÓN:
Sin evidencias de diseminación de primario conocido.